Descripción de hallazgos:
Examen técnicamente adecuado, con buena opacificación de la arteria pulmonar y sus ramas. No se observan defectos de llene en el árbol arterial pulmonar compatibles con trombos. Tronco de la arteria pulmonar de 40 mm de diámetro. Aumento de tamaño del corazón a expensas de ambas cámaras cardíacas, con mantención de la relación VD/VI < 1. Grandes vasos mediastínicos sin alteraciones. Ateromatosis cálcica aórtica. No se observan linfonodos mediastínicos aumentados de tamaño. Árbol traqueo-bronquial principal permeable. Bronquiectasias cilíndricas basales bilaterales algo más acentuada a izquierda Pulmones adecuadamente insuflados, sin imágenes de condensación ni nódulos Esqueleto torácico sin lesiones traumáticas ni infiltrativas evidentes. Acentuados cambios degenerativos en la columna toracoabdominal.

Impresión:
Examen sin evidencias de tromboembolismo pulmonar. Cardiomegalia global. Signos de hipertensión pulmonar. Bronquiectasias cilíndricas basales bilaterales algo más acentuada a izquierda. Ateromatosis cálcica aórtica.